Hallazgos: Adenopatías mediastínicas confluentes, ocupando la región supraaórtica, paratraqueal derecha y extendiéndose hasta el hilio pulmonar derecho, conformando una masa paratraqueal de aproximadamente 2 o 3 cm. Corazón aumentado de tamaño. Aorta torácica elongada y tortuosa con calcificación parietal. Adenopatías paraaórticas inferiores. Arteria pulmonar de calibre normal y permeable. Adenopatías en ambas regiones axilares. Tráquea y bronquios centrales permeables. Pulmones poco insuflados, bandas atelectásicas en lóbulo medio, língula y lóbulo inferior derecho. Tractos lineales densos de aspecto cicatriciales en el vértice izquierdo.
Impresión: Adenopatías mediastínicas, axilares compatibles con antecedente de sd. linfoproliferativo. Atelectasias pulmonares múltiples.